Tomografía computada de tórax

Hallazgos:
Árbol tráqueo-bronquial principal permeable. No se observan imágenes de condensación ni nódulos mayores a 4 mm. Estabilidad de los nódulos poligonales de hasta 3 mm ubicados en el lóbulo medio (imágenes 183 y 234) y en los segmentos apicoposterior del lóbulo superior izquierdo (imagen 79) y superior del lóbulo inferior izquierdo (imagen 139), probablemente linfonodos intra pulmonares. Superficies pleurales y pericardio sin alteraciones. No se observa derrame pleural. Corazón de tamaño normal. Grandes vasos mediastínicos de trayecto y calibre normales. Catéter venoso central derecho con el extremo distal en la vena cava superior, sin cambios de posición. No se observa linfonodos mediastínicos ni hiliares aumentados de tamaño. Esqueleto torácico sin lesiones de carácter agresivo.

Impresión:
Examen sin evidencia de diseminación torácica.